Tomografía computada de tórax

Hallazgos:
Examen técnicamente adecuado, con buena opacificación de la arteria pulmonar y sus ramas. Defecto de llene de la rama segmentaria del lóbulo medio y de las ramas subsegmentarias del lóbulo inferior derecho, compatibles con trombosis aguda. Tronco de la arteria pulmonar de 31 mm de diámetro. Cámaras cardiacas de tamaño conservado, con relación VD/VI < 1. Grandes vasos mediastínicos sin alteraciones. No se observan linfonodos mediastínicos aumentados de tamaño. Superficies pleurales y pericardio sin alteraciones. Árbol traqueo-bronquial principal permeable. Signos de enfermedad pulmonar difusa caracterizada por focos parcheados de atenuación en vidrio esmerilado de distribución aleatoria (central y periférica), escasas imágenes reticulares y algunas imágenes de bronquiectasias por tracción, sin cambios significativos. No se observa panal. Bronquiectasias centrales en ambos lóbulos superiores y segmento superior del lóbulo inferior derecho. Ya no se observa la opacidad focal descrita en el segmento posterior del LSD. Patrón de atenuación en mosaico bilateral con áreas de menor atenuación y disminución del calibre de los vasos. Mínimo enfisema paraseptal. No observo focos de condensación ni nódulos. Esqueleto torácico sin lesiones traumáticas ni infiltrativas evidentes.

Impresión:
Tromboembolismo pulmonar agudo de la rama segmentaria del lóbulo medio y de ramas subsegmentarias del lóbulo inferior derecho, sin signos de sobrecarga del VD. Signos de hipertensión pulmonar Enfermedad pulmonar intersticial con elementos de fibrosis (patrón inconsistente con UIP), sin cambios significativos. Mínimo enfisema paraseptal.